TC DE TÓRAX

HALLAZGOS:
Árbol traqueo bronquial principal permeable. Bandas atelectásioas en lóbulos inferiores y lóbulo medio. No se observan imágenes de condensación ni nódulos. Grandes vasos mediastínicos de trayecto y calibre normal. Adenopatías paracardíacas derechas de hasta 7 mm. Aumento de la densidad del tejido adiposo rodeando las estructuras vasculares, con aspecto de edema. Cateter de quimioterapia en tronco venoso braquiocefálico izquierdo. Corazón de tamaño normal. Derrame pleural laminar a derecha. Esqueleto torácico sin alteraciones. Liquido perihepático y periesplénico.

IMPRESIÓN DIAGNÓSTICA:
Adenopatias mediastínicas paracardiacas. Ascitis.